Tomografía computada de tórax
Hallazgos: Árbol tráqueo-bronquial principal permeable. Aorta de calibre normal. Dilatacion de la arteria pulmonar, presenta un calibre de 32mm. Pulmones bien insuflados. Patrón difuso de vidrio esmerilado, reticulado intralobulillar y bronquiectasias por tracción, asociado a áreas de atrapamiento aéreo, con leve predominancia en lobulos medio y superior. No se observa derrame pleural. Linfonodos paratraqueales y subcarinales aumentados de tamaño, el mayor de ellos de 12mm. Corazón aumentado de tamaño.
Impresión diagnóstica: Hallazgos compatibles con neumonitis por hipersensibilidad crónica. Signos de hipertensión pulmonar. Cardiomegalia.